Informe de TC de tórax

Hallazgos:
El tronco de arteria pulmonar es de calibre normal. Las ramas intrapulmonares se observan permeables, no hay imágenes de tromboembolismo. Aorta torácica de calibre conservado. Corazón de tamaño normal, sin dilatación de VD. Acentuada disminución de volumen del pulmón derecho con atelectasia cicatricial completa y áreas quísticas en el lóbulo superior, disminución de volumen y consolidación periférica del lóbulo inferior derecho. En el campo pulmonar izquierdo se observa múltiples nódulos de entre 3 y 14 mm, algunas opacidades nodulares en vidrio esmerilado. Atelectasia cicatricial parcial de la región medial del lóbulo superior y del segmento superior del lóbulo inferior izquierdos. Lesión quística de 12 mm, con paredes levemente engrosadas (2 mm) en lóbulo superior izquierdo. No se demostró lesiones óseas destructivas, esternotomía con sutura de alambre, consolidada.

Impresión:
Examen negativo para tromboembolismo pulmonar. Consolidaciones periféricas del lóbulo inferior derecho, y opacidades mal delimitadas del lóbulo superior izquierdo, posiblemente inflamatorio- infecciosos. Múltiples nódulos pulmonares izquierdos, que plantea diagnóstico diferencial entre implantes secundarios versus lesiones inflamatorias, se sugiere controlar con tomografía en 6 semanas. Lesión quística de pared engrosada del lóbulo superior izquierdo.